Informe de TC de tórax
Hallazgos: Tráquea y bronquios principales permeables. Se mantiene de similares características el derrame pleural bilateral complicado mayor a izquierda, con signos de organización y realce de las hojas pleurales, a izquierda persisten algunas burbujas de gas en su espesor. Imágenes lineales hiperdensas en el ápice izquierdo. Leve disminución de tamaño del trayecto líquido en las partes blandas entre la pleura y los planos superficiales de la pared torácica anterolateral izquierda. Se mantiene el patrón micronodular bilateral. Han aumentado los signos de edema pulmonar. El tronco de la arteria pulmonar se encuentra dilatado y mide 38 mm. Se mantienen las adenopatías mediastínicas de centro hipodenso. El drenaje multipropósito basal derecho con extremo en el receso posterolateral del espacio pleural. Resto del estudio sin cambios.